Hallazgos: Examen con buen nivel de contraste en la arteria pulmonar, aunque con leve artefacto por movimiento cardíaco. En estas condiciones, no se observa defectos de llene compatibles con trombos. Tronco de la arteria pulmonar de calibre normal, mide 21 mm de diámetro. Cámaras cardiacas de tamaño conservado, con relación VD/VI < 1. Restantes vasos mediastínicos sin alteraciones. No se observa linfonodos mediastínicos aumentados de tamaño. Derrame pleural leve bilateral. Árbol traqueo-bronquial principal permeable. Atelectasias de segmentos posteriores en ambas bases. No se observa condensaciones ni nódulos pulmonares sospechosos. Nódulo calcificado en el lóbulo superior izquierdo, benigno. Esqueleto torácico sin lesiones traumáticas ni infiltrativas.
Impresión diagnóstica: Examen sin evidencias de tromboembolismo pulmonar. Derrame pleural bilateral leve. Atelectasias bibasales.